TC de tórax

Hallazgos:
Tráquea y bronquios de calibre normal, permeables. No se identifican nódulos pulmonares de aspecto sospechoso mayores de 3 mm ni focos de condensación. Superficies pleurales y pericardio sin alteraciones. Corazón de tamaño normal. Calcificaciones en arterias coronarias. Aorta de calibre normal, con placas calcificadas en el cayado y aorta descendente. Tronco vasculares supraaórticos de configuración habitual, con placas calcificadas en subclavia izquierda. No se identifican adenopatías en el mediastino. Esqueleto torácico sin lesiones de aspecto agresivo. Fractura parcialmente consolidada en arco anterior de la quinta y sexta costilla derechas con esclerosis en los márgenes. No se asocian a la presencia masas de partes blandas. Cambios degenerativos de la columna dorsal.

Impresión diagnóstica:
Leve ateromatosis aorto coronaria y de vasos supraaórticos. Fracturas parcialmente consolidadas en arcos costales anteriores de la quinta y sexta costilla derechas.